TC DE TÓRAX

DESCRIPCIÓN DE HALLAZGOS:
Árbol traqueo-bronquial principal permeable, con engrosamiento difuso de la pared bronquial. Dilataciones bronquiales cilíndricas en los lóbulos inferiores. Pulmones adecuadamente insuflados, sin imágenes de condensación. Nódulo pulmonar sólido de 4 mm ubicado en el segmento apicoposterior del lóbulo superior izquierdo (imagen 139), sin cambios. Otro pequeño nódulo de 3 mm en el segmento anterior del lóbulo superior derecho (imagen 157). Enfisema paraseptal leve de predominio en lóbulos superiores. Superficies pleurales y pericardio sin alteraciones. Corazón de tamaño conservado. No hay representación de la vena yugular interna derecha y se observa algunas colaterales venosas en la pared torácica superior derecha. Restantes vasos mediastínicos permeables. Placas de ateroma parietales aórticas predominantemente hipodensas, de superficie vulnerable en el arco y porción descendente. Dilatación sacular del arco aórtico de aproximadamente 16 mm en profundidad, con placa ateromatosa en su interior. Adenopatía subaórtica, subcarinal e hiliares derechas de hasta 12 mm, levemente de mayor tamaño respecto a estudio previo. No se observa lesiones óseas infiltrativas. Reservorio de quimioterapia en pared torácica derecha con extremo del catéter en vena subclavia derecha, con un loop distal. Nódulo de baja densidad de 11 mm en el plano subcutáneo de la región pectoral derecha, sin cambios. Pequeña hernia hiatal por deslizamiento.

IMPRESIÓN DIAGNÓSTICA:
Pequeño nódulo pulmonar del lóbulo superior izquierdo, sin cambios. Enfisema pulmonar. Adenopatías mediastínicas e hiliares derechas, de leve mayor tamaño. Ateromatosis aortocoronaria. Aneurisma sacular del arco aórtico. Signos de trombosis venosa crónica yugular interna derecha. Pequeña hernia hiatal. Bronquiectasias bibasales.